Descripción de hallazgos: Vía aérea central permeable. No se identifican condensaciones en el parénquima pulmonar. Se identifican dos nódulos de 4 mm ubicados en el segmento anterior del lóbulo superior derecho y segmento medial del lóbulo medio. No se observa derrame pleural. No se observa derrame pericárdico. Grandes vasos mediastínicos de trayecto y calibre normales. Corazón de tamaño normal. Se observan algunos linfonodos de hasta 10 mm a nivel de la ventana aortopulmonar. No se observan masas mediastínicas. Incidentalmente se observa esteatosis hepática.
Impresión: Pequeños nódulos pulmonares de naturaleza indeterminada. Esteatosis hepática difusa.